TC DE TÓRAX
HALLAZGOS: Árbol tráqueo bronquial principal permeable. Grandes vasos mediastínicos de trayecto normal. Ateromatosis de aorta y arterias coronarias. Pulmones adecuadamente insuflados, con banda atelectásica cicatricial en el segmento ápico posterior del lóbulo superior izquierdo. No se observan otros focos de condensación ni nódulos mayores a 3 mm. Leve enfisema centro lobulillar. Leve derrame pleural bilateral. No se observan linfonodos mediastínicos aumentados de tamaño. Corazón aumentado de tamaño. Leve derrame pericárdico. Espondilosis dorsal.
IMPRESIÓN DIAGNÓSTICA: Leve derrame pleural bilateral. Corazón aumentado de tamaño. Leve derrame pericárdico. Ateromatosis de aorta y arterias coronarias.